Descripción de hallazgos:
Árbol traqueo-bronquial principal permeable. No se observa focos de condensación. Nódulos de hasta 3 mm calcificados, benignos. Nódulo sólido de 5 mm en el segmento anterior del lóbulo superior derecho (imagen 131). Nódulo de 8 mm en segmento medial de lóbulo medio (imagen 199) parcialmente calcificado. Varios nódulos menores de 6 mm bilaterales. Patrón micronodular pulmonar bilateral de distribución perilinfática, con mayor compromiso de los lóbulos superiores, de predominio a derecha. Patrón de atenuación en mosaico pulmonar bilateral, con tenue vidrio esmerilado parcheado, sin categórico atrapamiento aéreo en adquisición en espiración. No se observa derrame pleural ni pericárdico. Corazón de tamaño normal. Stents coronarios izquierdos en circunfleja y descendente anterior. Grandes vasos mediastínicos de calibre y trayecto normales. Algunas calcificaciones en coronaria derecha y aorta. No se observa linfonodos mediastínicos aumentados de tamaño, algunos de ellos parcialmente calcificados pretraqueales inferiores derechos e hiliares izquierdos. Esqueleto torácico sin lesiones traumáticas ni destructivas. Tornillos en cabeza humeral derecha. Litiasis renales derechas, no obstructivas. Aumento de densidad del tejido adiposo de la raíz del mesenterio.

Impresión:
Patrón micronodular perilinfático de lóbulos superiores y algunos signos enfermedad pulmonar difusa, compatibles con neumoconiosis (silicosis). Pequeños nódulos pulmonares bilaterales de aspecto inespecífico. Ateromatosis aorto-coronaria. Litiasis renal derecha. Aumento de densidad del tejido adiposo de la raíz del mesenterio, que puede corresponder a paniculitis mesentérica.